TC DE TÓRAX

HALLAZGOS:
Vía aérea principal permeable. No se observa imágenes de condensación. Nódulo pulmonar de 4 mm. en el segmento apical del lóbulo superior derecho. Pequeños nódulos completamente calcificados para-cisurales bilaterales, benignos. No se observa derrame pleural ni neumotórax. Vasos mediastínicos de trayecto y calibre normales. Reservorio de quimioterapia izquierdo con catéter subclavio izquierdo con extremo en tronco braquiocefálico derecho. En relación al trayecto del catéter, a nivel de la unión de la vena yugular interna izquierda con la vena subclavia se identifica un defecto de llene luminar sugerente de trombo. Corazón de tamaño normal. No se observa linfonodos mediastínicos mayores de 10 mm. Cambios de aspecto postquirúrgicos a nivel del esófago distal, con signos de esófago entero-anastomosis.

IMPRESIÓN:
Nódulo pulmonar derecho de naturaleza indeterminada. Trombosis venosa subclavia izquierda en relación a trayecto de catéter.